Hallazgos: Árbol tráqueo-bronquial principal permeable. Grandes vasos mediastínicos de trayecto y calibre normal. Pulmones bien insuflados, sin imágenes de condensación ni nódulos. No se observa derrame pleural. No se observa linfonodos mediastínicos aumentados de tamaño. Corazón de tamaño normal. Esternon sin alteraciones anatómicas y con inclinación dentro de límites normales (menor a 5 grados) Índice de Haller de 3,1. Convexidad e incurvacion anterior bilateral de los cartílagos costales de la octava a la décima costilla, lo que los hace prominentes. No observo alteraciones oseas costales.
Impresión: Convexidad anterior de los cartílagos costales (octavo a décimo).